TC de tórax

Hallazgos:
Tráquea y bronquios principales permeables, de calibre normal. Parénquima pulmonar de estructura normal sin focos de condensación. No se observa derrame pleural. Grandes vasos de trayecto normal. La aorta ascendente mide 29 mm y la descendente 20 mm. El tronco de la arteria pulmonar mide 21 mm. Corazón de tamaño normal. Pericardio sin alteraciones. Linfonodos mediastínicos, hiliares y parietales normales.

Impresión diagnóstica:
Sin hallazgos patológicos.